Informe de TC de tórax
Hallazgos: Vía aérea principal permeable. No se observa focos de condensación no nódulos mayores de 4 mm. No se observa derrame pleural. Grandes vasos mediastínicos de calibre y trayecto conservado. Corazón de tamaño normal. Linfonodos mediastínicos de tamaño normal. Reservorio de quimioterapia en pared torácica anterior izquierda con catéter con extremo en vena cava superior.
Impresión diagnóstica: Examen sin evidencias de diseminación intra-torácica de enfermedad de base.